TOMOGRAFÍA COMPUTADA DE TÓRAX
DESCRIPCIÓN DE HALLAZGOS: Vía aérea principal permeable. No se observa focos de condensación. Pequeño nódulo de 2 mm periférico en el segmento lateral del lóbulo medio (imagen 76), presente en examen previo y sin cambios. Mínimo enfisema paraseptal en los lóbulos superiores. No se observa derrame pleural. Grandes vasos mediastínicos permeables y de calibre conservado. Corazón de tamaño normal. Linfonodos mediastínicos menores de 10 mm. Signos de mastectomía derecha y cambios de aspecto post quirúrgico en la región axilar derecha. Esqueleto torácico sin lesiones destructivas.
IMPRESIÓN DIAGNÓSTICA: Pequeño nódulo pulmonar en lóbulo medio, de naturaleza indeterminada, estable.